Tomografía computada de tórax
Descripción de hallazgos: Tráquea y bronquios permeables, de calibre normal. Tubo traqueal bien situado. Condensación de aspecto atelectásico basal posterior bilateral, asociado a derrame pleural marginal. No se observan evidentes defectos de llene en el territorio vascular. El tronco de la arteria pulmonar principal mide 26 mm. Corazón de tamaño normal. Pericardio sin alteraciones. Linfonodos hiliares y mediastínicos normales.
Impresión: Condensación de aspecto atelectásico basal posterior bilateral, asociado a leve derrame pleural.